TC de tórax

Hallazgos:
Árbol tráqueo-bronquial principal permeable. Grandes vasos mediastínicos de trayecto normal. Aorta elongada, con algunas calcificaciones parietales. El tronco de la arteria pulmonar mide 31 mm. Pulmones bien insuflados, con pequeñas bandas atelectásicas en el segmento apicoposterior del LSI. No se observan imágenes de condensación. No se observa derrame pleural. Leve engrosamiento de la cisura mayor. No hay linfonodos mediastínicos aumentados de tamaño. Corazón de tamaño normal. Adyacente a la aurícula derecha y aorta ascendente se observa una lesión lobulada de límites bien definidos, de baja densidad (10 UH) que mide 53 x 24 mm, sin cambios al comparar con examen previo. Para mejor caracterización en preciso el uso de contraste EV o evaluacion con RM. Lesiones óseas mixtas de predominio lítico en los arcos posteriores de la 3° y 10° costillas derechas, espina de la escápula ipsilateral, manubrio esternal y algunas vértebras dorsales. Se ha agregado una lesión lítica expansiva en la cuarta costilla izquierda en el arco anterior. Algunas lesiones se observan más escleróticas.

Impresión diagnóstica:
Examen sin hallazgos significativos en el parénquima pulmonar. Aumento de calibre de la arteria pulmonar. Lesiones óseas múltiples. Posible quiste pericardico.